TC de tórax
Hallazgos: Adecuada opacificación de la arteria pulmonar y sus ramas. No se observan defectos de llene en el árbol arterial pulmonar compatible con trombos. Tronco de la arteria pulmonar de 24 mm de diámetro. Cámaras cardíacas de tamaño conservado, con relación VD/VI menor a 1. Grandes vasos mediastínicos sin alteraciones. Árbol traqueo-bronquial principal permeable. No se observan imágenes de condensación, derrame pleural ni neumotórax. Atelectasias en el aspecto posterior de ambos lóbulos inferiores, sin variación. Resto del estudio sin cambios.
Impresión: Examen sin evidencia de tromboembolismo pulmonar.